Informe de TC de tórax
Hallazgos: Tráquea y bronquios principales permeables. Pulmones bien insuflados, bandas atelectásicas en ambos lóbulos inferiores. Nódulo subpleural alargado, de 3 mm en lóbulo inferior izquierdo (imagen 79). No observo lesiones óseas destructivas. Cambios degenerativos en la columna dorsal. Cambios ateromatosos con calcificación moderada de la aorta torácica. Nódulo hipodenso en el lóbulo derecho de la glándula tiroides, de aproximadamente 2 cm.
Impresión diagnóstica: Sin evidencia de diseminación torácica de primario conocido. Pequeño nódulo con aspecto de un linfonodo intrapulmonar. Ateromatosis aórtica. Nódulo tiroideo.